Informe de TC de tórax
Hallazgos: Árbol tráqueo-bronquial principal permeable. Enfermedad pulmonar difusa caracterizada por patrón de atenuación en mosaico y fibrosis, esta última expresada por retículo intralobulillar con bronquiectasias y bronquiolectasias por tracción. La distribución es central y periférica, sin gradiente apico basal. No se observa derrame pleural. No se observa linfonodos mediastínicos aumentados de tamaño. Corazón aumentado de tamaño. Pequeñas calcificaciones valvulares aórticas y en el anillo de la válvula mitral. Pericardio fino Grandes vasos mediastínicos de trayecto y calibre normal. Calcificaciones aórticas y en vasos arteriales supraaórticos.
Impresión diagnóstica: Enfermedad pulmonar difusa fibrosante con patrón inconsistente con UIP. Considerar la posibilidad de Neumonitis por hipersensibilidad o enfermedad del tejido conectivo. Ateromatosis cálcica de la aorta y vasos arteriales supraaòrticos. Calcificaciones en válvulas mitral y aórtica.